INFORME DE TC DE TÓRAX
DESCRIPCIÓN DE HALLAZGOS: Árbol traqueo-bronquial principal permeable. Opacidades en vidrio esmerilado parchadas en ambos lóbulos superiores. Moderado derrame pleural bilateral, que determina atelectasia de segmentos basal anterior, lateral y posterior derecho y basal lateral y posterior izquierdo. Corazón de tamaño normal. Pericardio sin alteraciones. Grandes vasos mediastínicos de trayecto y calibre normales. Se observan algunos linfonodos mediastínicos paratraqueales inferiores derechos aumentados de tamaño, de hasta 11mm, inespecíficas.
IMPRESIÓN DIAGNÓSTICA: Moderado derrame pleural bilateral, que determina atelectasia casi completa de ambos lóbulos inferiores. Opacidades parchadas en vidrio esmerilado en ambos lóbulos superiores, pueden tener un origen infeccioso.